Informe de TC de tórax
Descripción de hallazgos: Examen técnicamente adecuado, con buena opacificación de la arteria pulmonar y sus ramas. Defectos de llene de centrales en la arteria lobar superior derecha, con extensión hacia las ramas para el segmento apical y posterior. Se reconoce otro defecto de llene central en la rama para el segmento basal posterior del lóbulo inferior derecho, compatibles con trombos. Tronco de la arteria pulmonar de 27 mm de diámetro. Cámaras cardiacas de tamaño conservado, con relación VD/VI < 1. Grandes vasos mediastínicos sin alteraciones. Arterias bronquiales de calibre conservado. Ateromatosis calcificada aórtica y del origen de los vasos supraaórticos. No se observa linfonodos mediastínicos aumentados de tamaño. Superficies pleurales y pericardio sin alteraciones. Árbol traqueo-bronquial principal permeable. Atelectasias subsegmentarias bibasales. No se identifica nódulos sospechosos. Esqueleto sin lesiones infiltrativas. Incidentalmente se identifica un cálculo parcialmente calcificado de la vesícula.
Impresión: Hallazgos compatibles con tromboembolismo pulmonar agudo de las ramas pulmonar derechas, sin signos de sobrecarga ventricular. Atelectasias subsegmentarias bibasales. Ateromatosis calcificada aórtica y de los vasos supraaórticos. Colelitiasis.